Tomografía computada de tórax

Hallazgos:
Traquea y bronquios fuentes permeables. Grandes vasos mediastínicos de calibre y trayeto conservado. Pulmones bien insuflados. No se observan condensaciones. No se observa nódulos pulmonares mayores de 3 mm. Superficies pleurales sin alteraciones. Corazón de tamaño conservado. Pericardio sin alteraciones. No se observan linfonodos mediastínicos mayores a 10 mm. En ventana ósea no se observa lesiones óseas. En cortes abdominales altos, destacan algunas lesiones hipodensas hepáticas sugerentes de quistes simples.

Impresión:
Sin hallazgos significativos intratorácicos.